Informe de TC de tórax

Descripción de hallazgos:
Traquea y bronquios principales permeables, oclusion del bronquio lobar inferior derecho. Atelectasia de LID, con un area central tumefacta que coincide con la oclusion bronquial descrita, lo que le otorga el aspecto de una masa central, cuyo tamaño resulta dificil de determinar pues no se usó contraste. Masa de adenopatías confluentes en la región subcarinal. Moderado derrame pleural derecho, asociado a engrosamientos nodulares hacia su aspecto posterior, y adyacente al segmento lateral del LM. Extenso enfisema centrolobulillar y paraseptal de predominio en lóbulos superiores Nódulos de 3 y 2 mm en segmento lingular superior y en segmento apicoposterior del LSI Grandes vasos mediastínicos de trayecto y calibre normal. Calcificaciones aórticas y coronarias parietales. Corazón de tamaño normal. En cortes abdominales se ve adenopatía retroperitoneal de 12 mm. por detrás del hilio renal derecho.

Impresión:
Masa central del LID, asociada a oclusión del bronquio lobar. Masa de adenopatias mediastinicas. Moderado derrame pleural derecho, con engrosamientos nodulares de pleura parietal. Nódulos pulmonares en LSI. Adenopatía retroperitoneal. Enfisema pulmonar moderado.